TC de tórax
Descripción de hallazgos: Aorta torácica de calibre y trayecto conservados en todos sus segmentos. Placas de ateroma en la aorta descendente sin signos de complicación. Medidas de la aorta: Segmento Medida (mm) Anillo valvular aórtico 25.0 Porción sinusal 37.5 Unión sino-tubular 29.6 Aorta ascendente proximal 36.0 Aorta ascendente distal 34.0 Arco aórtico transverso 28.0 Arco aórtico distal 26.2 Istmo 25.7 Aorta descendente 28.0 Aorta infradiafragmática 23.0 Aorta a la altura del tronco celíaco 24.9 Aorta a la altura de la arteria mesentérica superior 22.2 Aorta a la altura de las arterias renales 19.3 Aorta infrarrenal 19.0 Tronco de la arteria pulmonar de 28 mm de diámetro. Corazón de tamaño normal. Linfonodos mediastínicos de tamaño normal. Superficies pleurales y pericardio sin alteraciones. Árbol traqueo-bronquial principal permeable. Pulmones adecuadamente insuflados, sin imágenes de condensación ni nódulos mayores a 4 mm. Cambios cicatriciales pleuro-pulmonares apicales bilaterales. Finas bandas atelectásicas bibasales Esqueleto torácico sin lesiones. Hígado de forma, tamaño y densidad conservada. Presenta dos lesiones quísticas, de hasta 13 mm en los segmentos VIII y IV b. Dilatación de vía biliar intra y extrahepatica de hasta 13 mm , a nivel de colédoco , sin un factor obstructivo evidente. Cambios posquirúrgicos de gastrectomía subtotal en manga. Hernia hiatal sin signos de complicación Clips quirúrgicos de colecistectomía. No se visualiza el riñon derecho. Nódulos tiroideos, el más evidente a derecha de 9 mm.
Impresión: Aterosclerosis aórtica. Examen sin evidencias de enfermedad aórtica aguda. Dilatación de vía biliar intra y extrahepatica, sin un factor obstructivo evidente. Quistes hepáticos de aspecto simple. Gastrectomía subtotal en manga. Hernia hiatal sin signos de complicación actual. Nódulos tiroideos.